TOMOGRAFÍA COMPUTADA DE TÓRAX

HALLAZGOS:
Artefacto de movimiento respiratorio que dificulta la evaluación correcta del parénquima pulmonar. Árbol traqueo bronquial principal permeable. Tortuosidad del trayecto de la tráquea, secundario a hipercifosis dorsal. Atelectasia de los lóbulos inferiores. Enfisema paraseptal leve en hemicampo derecho. Fino retículo subpleural y opacidades en vidrio esmerilado bilaterales. Leve derrame pleural bilateral mayor a derecha, laminar a izquierda. No se observa engrosamientos pleurales. Pericardio sin alteraciones. Cardiomegalia a expensas de cámaras derechas. Ateromatosis coronaria. Tortuosidad de la aorta y de los vasos supraaórticos, con placas parcialmente calcificadas. Linfonodo hiliar derecho de 13 mm de eje menor. No se observa adenopatías mediastínicas. Hipercifosis de la columna a dorsal, asociado a cambios degenerativos. Acuñamiento de T8, T10 y T12. Catéter yugular derecho con extremo distal en vena cava superior.

IMPRESIÓN:
Atelectasias bibasales. Leve derrame pleural bilateral mayor a derecha. Cardiomegalia. Ateromatosis aórtica , coronaria y de vasos supraaórticos. Fracturas por aplastamiento de cuerpos vertebrales dorsales.